Antecedentes clínicos:
Etapificación, tumor maligno del colon.

Hallazgos:
Vía aérea principal permeable. No se observa focos de condensación. Pequeños nódulos subpleurales y periféricos pulmonares bilaterales, todos de morfología poligonal, de hasta 6 mm. No se observa derrame pleural. Grandes vasos mediastínicos permeables y de calibre normal. Troncos supraaórticos elongados. Aumento difuso de tamaño de la glándula tiroides. Corazón de tamaño normal, sin derrame pericárdico. No se observaron adenopatías. Sin lesiones óseas de aspecto agresivo.

Impresión:
Pequeños nódulos subpleurales bilaterales, inespecíficos, posiblemente correspondan a linfonodos intrapulmonares. Bocio difuso.